TC DE TÓRAX

HALLAZGOS:
Examen técnicamente adecuado, con buena opacificación de la arteria pulmonar y sus ramas. No se observan defectos de llene en el árbol arterial pulmonar compatibles con trombos. Tronco de la arteria pulmonar de 28 mm de diámetro. Cámaras cardiacas de tamaño conservado, con relación VD/VI < 1. Leve a moderado derrame pericardico. Aorta de calibre normal. Dos catéteres venosos yugulares derechos con su extremo distal a nivel de la vena cava superior. No se observan linfonodos mediastínicos aumentados de tamaño. Tubo traqueal con su extremo distal a 9 mm de la carina. El árbol tráqueo-bronquial principal se encuentra permeable, con secreciones en traquea. Moderado neumotorax a izquierda, sin cambios y laminar a derecha. Derrame laminar basal derecho, con atelectasias pasivas del los segmentos basales del lóbulo inferior. Atelectasia de la língula y del lóbulo inferior izquierdo. Drenajes pleurales, derecho con extremo inferior en tercio medio del tórax y el izquierdo con su extremo en región apical. Sonda enteral con su extremo distal en estómago. Rasgos de fractura oblicuos arcos anteriores de la tercera, cuarta y quinta costilla izquierdas y cuarta y quinta derechas. Fractura del 5to cartílago costal izquierdo.

IMPRESIÓN DIAGNÓSTICA:
Examen sin evidencias de tromboembolismo pulmonar. Moderado neumotórax izquierdo, sin cambios y laminar a derecha. Atelectasia de língula y del lóbulo inferior izquierdo. Derrame pleural laminar derecho. Atelectasia de segmentos basales del lóbulo inferior derecho. Derrame pericárdico. Tubo traqueal en posición baja.